TC de tórax
Hallazgos: Árbol traqueo bronquial principal permeable. Opacidades reticulares periféricas, de predominio en zonas posteriores, algunas de ellas asociadas a bronquiolectasias por tracción y líneas subpleurales. Algunos focos de vidrio esmerilado, parcheado. No se observa panalización ni áreas de atrapamiento aéreo. Engrosamiento septal interlobulillar liso, bilateral periférico y mayor compromiso de segmentos basales. Nódulo pulmonar de aspecto poligonal de 10 mm, ubicado en cisura mayor izquierda (imagen 136), que dada su ubicación y forma podría corresponder a un linfonodo. No se observan focos de condensación. Leve enfisema centrolobulillar. Corazón de tamaño normal. Grandes vasos mediastínicos son de trayecto normal. El tronco de la arteria pulmonar mide 24 mm. Placas calcificadas en arco aórtico, aorta descendente y arteria coronaria. Linfonodos mediastínicos de tamaño normal. No se observan lesiones óseas traumáticas ni infiltrativas.
Impresión: Enfermedad pulmonar difusa con algunas áreas de fibrosis, de patrón indeterminado, en cuyo diagnóstico diferencial se podría mencionar toxicidad por drogas. Ateromatosis aortocoronaria. Se sugiere controlar.